Informe de TC de tórax
Hallazgos: Árbol tráqueo-bronquial principal permeable. Grandes vasos mediastínicos de trayecto y calibre normal. Placas cálcicas parietales en aorta y coronarias. Pulmones bien insuflados, sin imágenes de condensación. Nódulo pulmonar de 7 mm en el segmento anterior de LSI . Nódulo de 5 mm en segmento apicoposterior de LSI Nódulo de 4 mm en segmento lateral de LM. No se observa derrame pleural. No se observa linfonodos mediastínicos aumentados de tamaño. Corazón de tamaño normal. Ascenso de hemidiafragma derecho.
Impresión: Nódulos pulmonares de naturaleza indeterminada estables en número y tamaño respecto a control previo.